TC DE TÓRAX

DESCRIPCIÓN DE HALLAZGOS:
Árbol tráqueo-bronquial principal permeable. Grandes vasos mediastínicos de trayecto y calibre normales. Foco de condensación periférico de base pleural en el segmento superior de la língula, que mide aproximadamente 25 mm, con centro hipodenso y realce periférico. Atelectasias subsegmentarias en lóbulos inferiores, mayores a izquierda. Leve derrame pleural izquierdo. No se observa neumotórax. No se observa linfonodos hiliares ni mediastínicos aumentados de tamaño. Corazón de tamaño normal. Disminución difusa de densidad hepática. Esqueleto torácico sin evidencias de fracturas.

IMPRESIÓN:
Foco de condensación lingular. Por el antecedente de trauma torácico, se plantea como primera posibilidad contusión pulmonar y los diagnósticos diferenciales son infarto pulmonar y lesión inflamatoria-infecciosa. Parece poco probable lesión de origen neoplásico por su pequeño tamaño, realce periférico y componente hipodenso central predominante. Atelectasias subsegmentarias bibasales. Leve derrame pleural izquierdo. Esteatosis hepática.